TC DE TÓRAX
DESCRIPCIÓN DE HALLAZGOS: Tráquea y bronquios principales permeables. Numerosos nódulos pulmonares bilaterales distribuidos al azar de predominio basal, los de mayor tamaño corresponden a un nódulo de 24 mm en el segmento inferior de la língula (imagen 128) y un nódulo de 20 mm en lóbulo inferior izquierdo (imagen 138). No observo nódulos cavitados. Corazón y vasos del mediastino de calibre y trayecto conservados. No hay adenopatías mediastínicas o hiliares. No hay derrame pleural. En abdomen superior se observa numerosas imágenes de sustitución en el hígado. No observo lesiones óseas sospechosas.
IMPRESIÓN: Numerosos nódulos pulmonares compatibles con implantes secundarios.